Tomografía computada de tórax

Descripción de hallazgos:
Examen técnicamente adecuado, con buena opacificación de la arteria pulmonar y sus ramas. No se observan defectos de llene en el árbol arterial pulmonar compatibles con trombos. Tronco de la arteria pulmonar de 25 mm de diámetro. Cámaras cardiacas de tamaño conservado, con relación VD/VI < 1. Grandes vasos mediastínicos de calibre habitual. Leve ateromatosis calcificada aórtica. No se observan linfonodos mediastínicos aumentados de tamaño. Superficies pleurales y pericardio sin alteraciones. Árbol traqueo-bronquial principal permeable. Pulmones adecuadamente insuflados, sin imágenes de condensación ni nódulos. Tenues opacidades en vidrio esmerilado en la língula y en el segmento superior del lóbulo inferior izquierdo. Finas bandas atelectásicas subsegmentarias basales izquierdas. Fractura transversal del manubrio esternal de aspecto no reciente, parcialmente consolidada. Cambios postquirúrgicos de artrodesis de columna dorsal con barras y tornillos transpediculares en T10 y T12, sin aparición de fracturas de elementos de artrodesis ni óseas adyacentes. Fractura y Cambios postquirúrgicos de vertebroplastía de T11. Persiste fragmento óseo que determina moderada disminución del canal raquídeo. No han aparecido colecciones adyacentes al sitio quirúrgico.

Impresión:
Examen sin evidencias de tromboembolismo pulmonar. Tenues opacidades en vidrio esmerilado, que pueden tener un origen inflamatorio - Infeccioso. Fractura del manubrio esternal no reciente. Cambios postquirúrgicos de artrodesis de columna dorsal de T10 T12, con fractura y vertebroplastia de T11, sin cambios significativos.